TC de tórax
Hallazgos: Tráquea y bronquios principales permeables. En el parénquima pulmonar no se observan nódulos, focos de condensación ni signos de neumopatía intersticial. Superficies pleurales normales. Grandes vasos de configuración y calibre conservado. Ateromatosis aórtica y de troncos supraaórticos. Corazón de tamaño normal. No se observan linfonodos hiliares o mediastínicos aumentados de tamaño.
Impresión: Examen sin hallazgos significativos. No se observaron nódulos pulmonares.